TC de tórax
Hallazgos: Vía aérea principal permeable. Derrame pleural izquierdo moderado y leve a derecha, con densidad de agua y sin signos de organización No se observa neumotórax. Atelectasia completa del lóbulo inferior izquierdo y parcial de los lóbulos inferior derecho y medio. No se observa nódulos de carácter sospechoso ni condensaciones. Leve engrosamiento septal y opacidades en vidrio esmerilado en los lóbulos superiores. Grandes vasos mediastínicos permeables. Aumento de calibre del tronco de la arteria pulmonar, mide 32 mm. Corazón de tamaño normal, no se observa derrame pericárdico. Pequeño linfonodo paracardíaco derecho de 5 mm, inespecífico. No se observa linfonodos mediastínicos mayores de 10 mm. Catéter yugular derecho con extremo distal en vena cava superior. No se observa lesiones óseas destructivas. Pequeñas imágenes hiperdensas en la cabeza humeral derecha, inespecíficas.
Impresión: Derrame pleural bilateral mayor a izquierda. Atelectasias bilaterales. Dilatación del tronco de la arteria pulmonar. Leves signos congestivos pulmonares.